Informe de TC de tórax

Descripción de hallazgos:
Árbol traqueobronquial principal permeable. Engrosamiento peribronquial de bronquios principales y segmentarios. Opacidades mal definidas en vidrio esmerilado en ambos ápices pulmonares, la derecha presenta un área central más condensada. En el segmento lateral del lóbulo inferior derecho se observa una condensación redondeada con broncograma aéreo en su interior que mide aproximadamente 4 cm de diámetro, con un pequeño nódulo sólido adyacente de 6 mm. Múltiples imágenes de árbol en brote en ambos campos pulmonares distribuidos preferentemente en lóbulos inferiores. Pequeña condensación de aspecto atelectásico basal izquierda. Se observa en ambas bases tenues opacidades en vidrio esmerilado con leve engrosamiento septal. Leve derrame pleural izquierdo. Enfisema centrolobulillar y paraseptal bilateral de predominio en ambos lóbulos superiores con algunas bulas aisladas, la mayor apical derecha mide 2,5 cm. Silueta cardíaca de tamaño levemente aumentado. No se observa derrame pericárdico. Grandes vasos mediastínicos de calibre y trayecto habitual. El tronco de la arteria pulmonar mide 25 mm, la aorta ascendente 32 mm y la aorta descendente 26 mm. Placas parietales calcificadas en aorta ascendente, arco aórtico, aorta descendente, troncos supraaórticos y en arterias coronarias. Se observan algunas adenopatías paratraqueales izquierdas, subcarinales, en el arco aórtico e hiliares de predominio izquierdo. No se observan lesiones óseas patológicas significativas. Incidentalmente, se observa un nódulo en el lóbulo tiroideo derecho.

Impresión:
Focos de condensación y signos de bronquiolitis infecciosa. Condensación de aspecto nodular en el lóbulo inferior derecho que puede estar en el mismo contexto infeccioso, no pudiendo descartar una lesión neoplásica. Se sugiere controlar y eventualmente caracterizar con contraste. Derrame pleural izquierdo leve. Enfisema pulmonar. Ateromatosis aórtica, supraaórtica y coronaria.